Hallazgos: Tráquea y bronquios principales permeables. Grandes vasos mediastínicos de calibre conservado. Corazón de tamaño normal. Linfonodos mediastínicos de tamaño normal. Pequeños nódulos calcificados menores de 3 mm. en el lóbulo medio e inferior derecho. Tenues áreas con patrón reticular en los segmentos posteriores de lóbulos inferiores que impresionan corresponder a fenómenos hipoventilatorios. Opacidades lineales de aspecto residual en la língula. No se observan dilataciones bronquiales. No se observan focos de condensación ni masas pulmonares.
Impresión diagnóstica: Examen sin hallazgos significativos.